TC de tórax
Hallazgos: Árbol traqueo bronquial principal permeable. No se observan focos de condensación. Disminución de tamaño de los nódulos descritos en examen previo, el nódulo del segmento apicoposterior del lóbulo superior izquierdo actualmente mide 2 mm (medía 3 mm) y el del segmento anterior del lóbulo superior izquierdo, actualmente corresponde a una opacidad alargada mal definida de 6 mm. Los nódulos descritos en el lóbulo inferior derecho ya no se observan. Superficies pleurales y pericárdica sin alteraciones. Corazón de tamaño normal. Grandes vasos mediastínicos de calibre conservado, permeables. Catéter venoso central subclavio izquierdo con extremo distal en vena cava superior. Linfonodos mediastínicos de tamaño conservado. Esqueleto torácico sin lesiones traumáticas ni sustitutivas.
Impresión: Control de linfoma no Hodgkin con significativa disminución de tamaño de los nódulos pulmonares izquierdos y desaparición de los nódulos del LID.